Hallazgos:
Vía aérea principal permeable. Engrosamiento bronquial difuso. Enfisema paraseptal sustancial y centroacinar leve. Opacidades centrolobulillares en vidrio esmerilado bilaterales de predominio superior. Focos en vidrio esmerilado parcheados en ambos lóbulos inferiores, asociado a retículo intralobulillar, engrosamiento septal y bronquiolectasias por tracción. No se observa imágenes de condensación. Pequeño nódulo calcificado de 2 mm en el segmento anterior del LSI (imagen 129), benigno. Nódulo parcialmente calcificado de 4 mm en segmento medial del lóbulo medio (imagen 156). No se observa derrame pleural ni pericárdico. Corazón de tamaño normal. Grandes vasos mediastínicos de calibre normal. Ateromatosis aórtica. Adenopatías hiliar derecha de 10 mm y paracardíaca izquierda de 8 mm. No se observan lesiones óseas destructivas. Fractura antigua del aspecto anterior del cuarto arco costal izquierdo.

Impresión:
Enfisema pulmonar moderado. Leves cambios fibrosos basales que puede estar en contexto una enfermedad intersticial fibrosa inicial. Adenopatías hiliar derecha y paracardíaca izquierda. Ateromatosis aórtica.